TC DE TÓRAX

Antecedentes clínicos de Ca testicular en control. Se dispone de tomografía computada previa del 22 de marzo del 2018 para comparar. Hallazgos Tráquea y bronquios de calibre normal, permeables. Escasas secreciones en bronquio fuente derecho. Nódulos de 2 mm en lóbulo medio que no han variado respecto del control previo. No se han agregado otras lesiones nodulares pulmonares ni áreas de condensación. No hay evidencia de derrame pleural. Corazón de tamaño normal. Arteria pulmonar de calibre conservado. Aorta de calibre y trayecto normales. Tronco vasculares supraaórticos sin alteraciones. No se han agregado adenopatías en mediastino ni retrocrurales. No se identifican lesiones óseas.

IMPRESIÓN DIAGNÓSTICA:
Pequeños nódulos pulmonares, estables.